Tomografía computada de tórax

Descripción de hallazgos:
Tráquea permeable, con una disminución de calibre de la región subglótica a aproximadamente 6.1 cm de la carina, alcanzando un diámetro mínimo de 4 x 6 mm, con presencia de una membrana dependiente de su pared lateral derecha. Ademas existe un area de irregularidad del lumen mas cerca de la glotis, a unos 28 mm de esta, sin estenosis luminal significativa. Ocupación del lumen, probablemente por secreciones del bronquio lobar inferior derecho. No se observa focos de condenación. Fenómenos atelectásicos en el lóbulo inferior derecho. Pequeños nódulos pulmonares en el lóbulo superior derecho, menores de 3 mm. No se observa derrame pleural ni neumotórax. Aorta torácica aumentada de calibre en su porción ascendente hasta 41 mm, con algunas placas de ateroma a nivel del arco. El tronco de la arteria pulmonar mide aproximadamente 32 mm. Corazón aumentado de tamaño, a expensas del ventrículo izquierdo. Linfonodos mediastínicos de tamaño normal.

Impresión:
Estenosis traqueal subglótica según lo descrito. Ocupación del bronquio lobar inferior derecho. Dilatación de aorta ascendente. Aumento de calibre del tronco de la arteria pulmonar. Cardiomegalia con crecimiento del ventrículo izquierdo.